Informe de TC de tórax

Descripción de hallazgos:
Examen técnicamente adecuado, con buena opacificación de la arteria pulmonar y sus ramas, sin embargo con artefacto de movimiento lo que deterioran la calidad imagen. No se observan defectos de llene en el árbol arterial pulmonar compatibles con trombos. Tronco de la arteria pulmonar de 33 mm de diámetro. Cámaras cardiacas aumentada de tamaño, con relación VD/VI < 1. Signos de insuficiencia cardíaca, caracterizado por reflujo de contraste hacia las venas hepáticas. Grandes vasos mediastínicos sin alteraciones. Ateromatosis del arco aórtico. No se observan linfonodos mediastínicos aumentados de tamaño. Leve derrame pleural bilateral, de leve mayor cuantía derecha. Pericardio sin alteraciones. Árbol traqueo-bronquial principal permeable. Pulmones adecuadamente insuflados, sin imágenes de condensación ni nódulos mayores de 6 mm. Atelectasias subsegmentarias bibasales. Esqueleto torácico sin lesiones. Espondilosis dorsal.

Impresión:
Examen sin evidencias de tromboembolismo pulmonar. Aumento de calibre de la arteria pulmonar. Cardiomegalia, con signos de insuficiencia cardíaca. Leve derrame pleural bilateral. Ateromatosis aórtica.